Descripción de hallazgos: Traquea y bronquios principales permeables de calibre conservado. Los nódulos pulmonares ubicados en el segmento anterior del lóbulo superior izquierdo y segmento superior del lóbulo inferior izquierdo no presentan cambios significativos. La masa mediastínica anterior ha aumentado levemente de tamaño, actualmente mide 16,5 x 9,4 x 14 cm. Su estructura es heterogénea con el uso de contraste endovenoso con áreas de menor densidad en su espesor. Esta masa rechaza las estructuras vasculares adyacentes. La vía venosa se encuentra en vena innominada, la cual no presenta flujo demostrable y el drenaje se produce a través de colaterales. Ha disminuido el derrame pericardico al comparar con estudio previo. No se observan evidentes linfonodos mediastínicos aumentados de tamaño. Grandes vasos de calibre normal. Corazón de tamaño normal. Ha disminuido levemente el derrame pericárdico visible en estudio previo. Barra de estabilización y tornillos transpediculares en la región dorso lumbar.
Impresión: Neoplasia de mediastino anterior con leve aumento de tamaño al comparar con estudio previo. Nódulos pulmonares izquierdos sin variaciones significativas. Leve disminución del derrame pericárdico. Oclusión de la vena innominada.